Tomografía computada de tórax

Hallazgos:
Árbol traqueo-bronquial principal permeable. Pulmones adecuadamente insuflados, sin imágenes de condensación. Incipiente retículo subpleural en ambos lóbulos inferiores, que no desaparece completamente con la adquisición en prono. No se observa panalización. Pequeños nódulos de hasta 3 mm en el lóbulo medio (imágenes 120 y 133) y algunas opacidades nodulares pericisurales de morfología poligonal (imágenes 154 y 163) con aspecto de linfonodos intrapulmonares. No se observan otros nódulos mayores de 3 mm. Bronquiectasias cilíndricas en la periferia del segmento basal posterior del LID. Bandas atelectásicas en lóbulo medio y la língula. Superficies pleurales sin alteraciones. Corazón de tamaño normal. Pericardio sin alteraciones. Grandes vasos mediastínicos de trayecto y calibre normales. Algunas placas ateromatosas calcificadas en aorta descendente. No se observan linfonodos mediastínicos aumentados de tamaño. Linfonodo axilar izquierdo calcificado. Esqueleto torácico sin lesiones traumáticas ni destructivas evidentes. Leve ascenso del hemidiafragma izquierdo. Pequeña imagen nodular mamaria derecha de 6 mm.

Impresión:
Pequeños nódulos pulmonares sólidos, inespecíficos. Incipiente retículo subpleural bibasal, inespecífico. Bronquiectasias del lóbulo inferior derecho. Ateromatosis aórtica.